Tomografía computada de tórax
Hallazgos: Vía aérea principal permeable. No se observa imágenes de condensación. Fenómenos hipoventilatorios en los lóbulos inferiores. Nódulo sólido de 9 mm en el segmento posterior del lóbulo superior derecho. Dos nódulos sólidos de 7 y 8 mm en el lóbulo medio. Nodulo solido de 4 mm en el segmento apicoposterior del lóbulo superior izquierdo. No se observa derrame pleural ni neumotórax. Placas pleurales engrosadas bilaterales, con compromiso de pleural diafragmática y pequeñas calcificaciones en la izquierda. Se asocian a bandas parenquimatosas pulmonares en las bases y finas densidades lineales subpleurales. Grandes vasos mediastínicos de calibre normal. Corazón de tamaño normal. Linfonodos mediastínicos de tamaño normal.
Impresión diagnóstica: Nódulos pulmonares bilaterales de naturaleza indeterminada. Las placas pleurales bilterales y las alteraciones pulmonares basales son compatibles con enfermedad pleural relacionada a asbesto y asbestosis